Tomografía computada de tórax

Antecedentes clínicos:
Perforación esofágica. Esofaguectomía. Esofagostomía.

Hallazgos:
Vía aérea permeable. No se observan focos de condensación ni nódulos mayores de 5 mm. Leve aumento de atenuación en vidrio esmerilado periférico, bilateral con leve retículo, sin imágenes evidentes de fibrosis. Bandas atelectásicas basales izquierdas. No se observan nódulos mayores de 5 mm. Aorta de trayecto y calibre conservado. Arteria pulmonar de calibre normal. Ausencia el esófago de la región inferior. En el esófago cervical y lateralizada izquierda se observa una esofagostomía. A este nivel se visualiza un catéter que se ubica en el lumen esofágico en su extremo inferior y en la región intersomática cervical de C6-C7 en su extremo superior. no se observan colecciones. Linfonodos periesofágico superiores levemente aumentados de tamaño, de hasta 9 mm. Estructura ósea sin lesiones.

Impresión:
Esofaguectomía. Esofagostomía. Catéter en la región cervical de ubicación intersomático-esofágica.